TC de tórax

Descripción de hallazgos:
Árbol traqueo-bronquial principal permeable. Pulmones adecuadamente insuflados. Foco de vidrio esmerilado peri bronquial mal delimitado ubicado en el segmento superior del lóbulo inferior derecho (imagen 171). Atelectasia subsegmentaria segmento posterior lóbulo inferior derecho asociado a pequeña imagen de condensación que disminuye en decubito prono. Superficies pleurales y pericardio sin alteraciones. Corazón de tamaño normal. Grandes vasos mediastínicos de trayecto y calibre normales. No se observan linfonodos mediastínicos aumentados de tamaño. Esqueleto torácico sin lesiones traumáticas ni infiltrativas evidentes.

Impresión:
Foco en vidrio esmerilado del lóbulo inferior derecho, puede ser de naturaleza inflamatoria, se sugiere controlar.